Informe de TC de tórax
Antecedentes clínicos: Control. Limitación crónica al flujo aéreo. Comparación: Tomografía del 26 de junio de 2018.
Descripción de hallazgos: Tráquea y bronquios permeables. Enfisema pulmonar sin cambios significativos. No se observan focos de condensación. Persisten los nódulos pulmonares bilaterales, el mayor de ellos de 7 mm la base derecha (imagen 216). No han aparecido otros nódulos. Aumento de atenuación en vidrio esmerilado bibasal sin cambios. Superficies pleurales normales. Grandes vasos y corazón sin cambios. No se observan adenopatías hiliares o mediastínicas. Estructura ósea sin lesiones. Quiste hepático.
Impresión: Enfisema pulmonar. Nódulos pulmonares sin cambios.